HALLAZGOS: Adecuado contraste de la arteria pulmonar y sus ramas. No se identifica defectos de llene sugerentes de trombos. Tronco de la arteria pulmonar de calibre normal. Corazón de tamaño conservado. No se observa derrame pericárdico ni derrame pleural. Aorta torácica permeable de calibre normal. Pequeña en vena del segmento apicoposterior de lóbulo superior izquierdo, drenando en la vena innominada. No se observa adenopatías mediastínicas. Aumento de tamaño de linfonodos axilares bilaterales, mayores que en examen previo, alcanzan hasta 15 mm. Foco de condensación en el segmento basal posterior del lóbulo inferior izquierdo. Vía aérea principal permeable. No se observa nódulos pulmonares de carácter sospechoso. Esqueleto torácico sin lesiones destructivas.
IMPRESIÓN: Sin evidencias de tromboembolismo pulmonar. Foco de condensación del lóbulo inferior izquierdo. Drenaje venoso pulmonar anómalo parcial izquierdo a vena innominada. Adenopatías axilares, de mayor tamaño que en examen previo.